DESCRIPCIÓN DE HALLAZGOS:
Árbol traqueobronquial principal permeable. No se observan focos de condensación. Nódulo adosado a vaso, poligonal, de 3 mm en el segmento anterior del lóbulo superior izquierdo (imagen 82). Superficies pleurales y pericardio sin alteraciones. Corazón de tamaño normal. Calcificaciones coronarias derechas e izquierdas. Stent en arteria circunfleja. Grandes vasos mediastínicos de calibre normal. Ateromatosis cálcica marginal en arco aórtico y en el origen de la subclavia izquierda. No se observan placas ateromatosas calcificadas en la aorta ascendente ni descendente. Linfonodos mediastínicos de tamaño normal. Esqueleto torácico sin lesiones evidentes.

IMPRESIÓN:
Nódulo pulmonar izquierdo, benigno. Ateromatosis cálcica marginal aórtica y en el origen de la subclavia izquierda.